TC de tórax

Descripción de hallazgos:
Árbol tráqueo-bronquial principal permeable. Grandes vasos mediastínicos de trayecto y calibre normal. Placas calcificadas en las paredes aorticas. No se observa linfonodos mediastínicos aumentados de tamaño. Nodulos pulmonares en los siguientes segmentos (no presentan variación con respecto a examen previo). LOBULO SEGMENTO MM TIPO LSD posterior 4 sólido LM medial 3 sólido LM lateral 4 sólido LID basal medial 3 sólido Nódulo de 10 mm endoluminal en bronquio subsegmentario anterior del LSI, con dilatación bronquial hacia distal e impactación mucosa de éste. Escasas imágenes de enfisema centrolubilillar. No se observa derrame pleural. Corazón de tamaño normal. En cortes abdominales altos destancan quistes renales derechos, fosa renal izquierda ausente.

Impresión:
Nodulos pulmonares de naturaleza indeterminada, estables en tamaño. Nódulo endobronquial y broncocele del lobulo superior izquierdo sin variaciones.